Hallazgos: Vía aérea principal permeable. Leve enfisema centroacinar y paraseptal. Condensación pulmonar con atenuación en vidrio esmerilado circundante y broncograma aéreo ubicada en el segmento lateral. Se identifican otros dos focos de menor tamaño con similares características en los segmentos lingular superior y basal posterior del lóbulo inferior izquierdo. No se observan nódulos sospechosos. Superficies pleurales y pericardio sin alteraciones. Corazón de tamaño normal. Grandes vasos mediastínicos de trayecto y calibre conservados. El tronco de la arteria pulmonar mide aproximadamente 24 mm. Ateromatosis aórtica y de vasos supraaórticos. No se observan linfonodos mayores de 10 mm. No se identifican lesiones óseas traumáticas ni destructivas.
Impresión diagnóstica: Focos de condensación con atenuación en vidrio esmerilado periférica bilaterales. Considerar aspergilosis angioinvasiva dentro de los diagnosticos diferenciales Enfisema pulmonar leve. Ateromatosis aórtica y vasos supraaórticos.